INFORME DE TC DE TÓRAX

Antecedentes: EPOC exacerbado. Antecedentes: Árbol traqueo bronquial principal permeable. Disminución del volumen pulmonar derecho. Enfisema paraseptal leve, mayor hacia los lóbulos superiores. Atelectasia basal derecha y subsegmentarias del lóbulo inferior izquierdo. Nódulo de 4 mm en segmento basal lateral del lóbulo inferior derecho (imagen 148). Otro nódulo de 3 mm en la língula (imagen 114). Superficies pleurales y pericardio sin alteraciones. Corazón de tamaño normal. Grandes vasos mediastínicos de trayecto y calibre normales. Placas cálcicas en aorta descendente. No se observa linfonodos mediastínicos aumentados de tamaño. Esqueleto torácico sin lesiones traumáticas ni destructivas. Catéter venoso yugular derecho con extremo distal en vena cava superior. Nódulo hipodenso en el lóbulo tiroideo derecho de 14 mm. Sonda de enteral con extremo distal en estómago.

IMPRESIÓN:
Enfisema pulmonar leve. Atelectasias en ambos lóbulos inferiores. Nódulos pulmonares inespecíficos. Ateromatosis aórtica. Nódulo tiroideo derecho.